Tomografía computada de tórax
Descripción de hallazgos: Examen técnicamente adecuado, con buena opacificación de la arteria pulmonar y sus ramas. Defectos de llene centrales que comprometen la ramas lobar, segmentarias y subsegmentarias para el LII, rama para el segmento posterior del LSD y subsegmentarias apicales del LSD, laterales del LM y ápicoposterior del LSI. No se observan focos de condensación. Atelectasias subsegmentarias bibasales. Tronco de la arteria pulmonar de 21 mm de diámetro. Cámaras cardiacas de tamaño conservado, con relación VD/VI < 1. Grandes vasos mediastínicos sin alteraciones. No se observan linfonodos mediastínicos aumentados de tamaño. Superficies pleurales y pericardio sin alteraciones. Árbol traqueo-bronquial principal permeable. Esqueleto torácico sin lesiones.
Impresión: Tromboembolismo pulmonar de aspecto agudo que compromete la arteria para el LII, rama para el segmento posterior del LSD y ramas subsegmentarias apicales del LSD, laterales del LM y ápicoposterior del LSI, sin signos de sobrecarga de cavidades derechas.